Hallazgos:
Árbol tráqueo-bronquial principal permeable. Pulmones sin imágenes de condensación. Fenómenos atelectásicos basales bilaterales. Pequeña opacidad pulmonar periférica apical derecha de 12 mm, inespecífica. No se observan nódulos pulmonares mayores de 3 mm. Derrame pleural laminar bilateral. No se observa linfonodos mediastínicos aumentados de tamaño. Grandes vasos mediastínicos de trayecto y calibre normales. Corazón de tamaño normal. Tiroides de tamaño aumentado en forma difusa. Imagen hiperdensa adyacente al aspecto posterior del lóbulo tiroideo izquierdo. Catéter central derecho con extremo en vena cava superior. Pequeña hernia diafragmática posterior izquierda con contenido adiposo.

Impresión diagnóstica:
Fenómenos atelectásicos bibasales. Derrame pleural laminar bilateral. Bocio difuso.